Descripción de hallazgos:
Árbol traqueo-bronquial principal permeable. Neumotórax izquierdo que determina leve desviación de estructuras mediastínicas hacia contralateral, entre 15-20%. Moderada disminución de ambos lóbulos pulmonares izquierdos. Pequeñas quistes de espacio aéreo subpleurales apicales izquierdos. Colección aérea pleural en región apical del hemitórax derecho y material de sutura asociado a bronquiolectasias y opacidades lineales en segmento apical del lóbulo superior derecho. No se observan imágenes de condensación. Leve derrame pleural izquierdo, marginal y pequeña área atelectasia adyacente. Pericardio sin alteraciones. Corazón de tamaño normal. Grandes vasos mediastínicos de trayecto y calibre normales. No se observan linfonodos mediastínicos aumentados de tamaño. Esqueleto torácico sin lesiones traumáticas ni infiltrativas evidentes.

Impresión diagnóstica:
Neumotórax izquierdo leve a moderado. Leve derrame pleural izquierdo, marginal. Pequeños quistes subpleurales apicales izquierdos. Colección aérea pleural apical derecha. Cambios post quirúrgicos en segmento apical del LSD.